Informe de TC de tórax
Descripción de hallazgos: Arbol tráqueo bronquial principal permeable. Algunas bronquiectasias centrales de predominio en lóbulos inferiores. No se observan focos de condensación ni nódulos. No se observa derrame pleural. Pericardio sin alteraciones. Corazón de tamaño normal. Grandes vasos mediastínicos de trayecto y calibre normales. Calcificaciones parietales aórticas. No se observa linfonodos mediastínicos aumentados de tamaño. Numerosas lesiones líticas de aspecto agresivo en cuerpos vertebrales de predominio en T6, T9 y T11, donde además se observa acuñamiento anterior de los cuerpos vertebrales. También se observa compromiso difuso de esternón, costillas, escápulas y ambas cabezas humerales.
Impresión diagnóstica: Lesiones líticas de aspecto agresivo que comprometen en forma difusa el esqueleto torácico. Considerar dentro del diagnóstico diferencial mieloma múltiple. Acuñamiento de cuerpos vertebrales de T6, T9 y T11.